Informe de TC de tórax

Hallazgos:
Árbol traqueo-bronquial permeable. Leve engrosamiento bronquial. Pulmones sin imágenes de condensación. Se observa nódulos sólidos, calcificados, bilaterales, el mayor mide 4 mm, benignos. Nódulo de 5 mm en el lóbulo inferior derecho (imagen 202. Nódulo de 3 y 5 mm en la língula (imagen 188 y 168). Bandas atelectásicas bibasales y lingulares. Leve enfisema centrolobulillar de predominio en lóbulos superiores. Superficies pleurales y pericardio sin alteraciones. Corazón de tamaño normal. Grandes vasos mediastínicos de calibre y tamaño sin alteraciones. Ateromatosis cálcica del arco aórtico y de los vasos supraaórticos. No se observan linfonodos mediastínicos mayores de 10 mm. Espondilosis dorsal. Esqueleto torácico sin lesiones traumáticas ni infiltrativas. Colelitiasis como hallazgo incidental.

Impresión diagnóstica:
Signos inflamatorios bronquiales. Pequeños nódulos pulmonares inespecíficos. Ateromatosis cálcica de la aorta y de los vasos supraaórticos.